Hallazgos: En el territorio vascular pulmonar no se observan defectos de llene que sugieran trombos. El tronco de la arteria pulmonar de calibre normal, mide 20 mm. Corazón de tamaño normal. La relación VD - VI es menor de 1. Aorta torácica de trayecto y calibre conservado. No se observan adenopatías hiliares o mediastínicas. Nódulo de mediastino anterior de 11 mm, sin variaciones. Linfonodos cervicales inferiores y axilares normales. Tráquea y bronquios permeables. Signos enfermedad pulmonar intersticial con algunas áreas de fibrosis, especialmente en el lóbulo inferior derecho, sin cambios significativos al comparar con estudio anterior de octubre de 2015. No se observan focos de condensación ni nódulos sospechosos. Superficies pleurales normales, sin derrame. Fractura del arco anterior de la cuarta costilla izquierda con signos de consolidación en evolución. Disminución de altura de cuerpo vertebral dorsal medio y de L1. Signos de daño hepático crónico y circulación colateral.
Impresión: Examen sin hallazgos sugerentes tromboembolismo pulmonar. Enfermedad pulmonar intersticial con elementos de fibrosis, sin cambios significativos. Nódulo sólido mediastino anterior, sin cambios. Fractura costal izquierda.